Informe de TC de tórax

Hallazgos:
Examen técnicamente adecuado, con buena opacificación de la arteria pulmonar y sus ramas. No se observan defectos de llene en el árbol arterial pulmonar compatibles con trombos. Tronco de la arteria pulmonar de calibre normal, mide 25 mm. Corazón globalmente aumentado de tamaño, especialmente con crecimiento de las aurículas. Leve derrame pericárdico. Aorta torácica de calibre conservado. Placas de ateroma parietales parcialmente calcificadas aórticas y en troncos supraaórticos. Linfonodos mediastínicos de tamaño normal. Vía aérea principal permeable. Leve dilatación bronquial y banda lineal parenquimatosa en el lóbulo superior izquierdo, de aspecto residual, sin cambios. Engrosamiento de las paredes bronquiales de ambos lóbulos inferiores. No se observa focos de condensación ni nódulos sospechosos. Atelectasias lineales subsegmentarias en los lóbulos inferiores. Imagen quística de 27 mm en el lóbulo inferior derecho, inespecífica, estable. No se observa derrame pleural. Vesícula biliar con finas calcificaciones parietales e intraluminales. Stent de vía biliar y aerobilia..

Impresión:
Examen sin evidencias de tromboembolismo pulmonar. Leve engrosamiento bronquial bilateral, de posible origen inflamatorio infeccioso. Cardiomegalia, con crecimiento biauricular. Leve derrame pericárdico. Ateromatosis cálcica aórtica y de troncos supraaórticos.